Descripción de hallazgos: Se logra adecuado contraste a nivel de arteria pulmonar y ramas segmentarias. No se observan defectos de llene sugerentes de trombos en las ramas principales y segmentarias de la arteria pulmonar. Arteria pulmonar de calibre normal a nivel de la bifurcación, con un diámetro de 24 mm. Cámaras cardiacas de tamaño normal, sin desviación de septo y con relación VD/VI menor a 1. Grandes vasos mediastínicos de trayecto y calibre normal. Placas de ateroma en la aorta y en vasos supraaórticos, algunas calcificadas. No se observa derrame pleural. No se observa linfonodos mediastínicos aumentados de tamaño. Arbol tráqueo-bronquial principal permeable. Tráquea con morfología en vaina de sable, que irregularidad que compromete su pared cartilaginosa lateral derecha. Pulmones bien insuflados, sin imágenes de condensación. Nódulo sólido en el segmento basal lateral del lóbulo inferior derecho de 5 mm. Discreto enfisema centrolobulillar. Vesicular biliar repleta de cálculos, y con calcificaciones parietales. Granulomas calcificados hépatoesplénicos.
Impresión: Examen negativo para tromboembolismo pulmonar. Enfisema pulmonar leve. Leve irregularidad parietal de la tráquea, de naturaleza indeterminada. Nódulo pulmonar sólido del lóbulo inferior derecho de naturaleza indeterminada. Colelitiasis. Vesícula en porcelana.